TOMOGRAFÍA COMPUTADA DE TÓRAX

HALLAZGOS:
Vía aérea principal permeable. Se ha retirado el tubo traqueal. No identifico focos de condensación. No han aparecido nódulos sospechosos. Bandas atelectásicas subsegmentarias bibasales. Leve derrame pleural izquierdo y mínimo a derecha, sin signos de loculación. Sin neumotórax. Corazón de tamaño normal, sin derrame pericárdico. Grandes vasos mediastínicos permeables. Catéter venoso yugular derecho con extremo distal en aurícula derecha, sin cambios de posición. No identifico adenopatías mediastínicas. Persiste hernia hiatal con ascenso de leve cantidad de ascitis al tórax. Ginecomastia bilateral, sin cambios. Esqueleto torácico sin aparición de lesiones de aspecto agresivo.

IMPRESIÓN:
Atelectasias subsegmentarias bibasales. Leve derrame pleural a izquierda y mínimo a derecha. Hernia hiatal.